TC de tórax

Descripción de hallazgos:
Examen limitado por artefacto de movimiento, con adecuada opacifación de ramas pulmonares. Se observan defectos de llene en ramas de la arteria pulmonar para el segmento apico-posterior del lóbulo superior izquierdo, de la língula, segmento anterior del lóbulo superior derecho, y lóbulo medio compatibles con trombos. Tronco de la arteria pulmonar de 30 mm de diámetro. Aumento de tamaño de cámaras cardiacas derechas con relación VD/VI > 1. Resto de grandes vasos mediastínicos de calibre normal. Adenopatías paratraqueales inferiores derecha de hasta 11mm. Leve derrame pleural derecho, de aspecto denso. Pericardio sin alteraciones. Tráquea y bronquios principales permeables. Atelectasias subsegmentarias en lóbulo medio y ambos lóbulos inferiores. Esqueleto torácico sin lesiones traumáticas ni infiltrativas evidentes. Aerobilia.

Impresión:
Tromboembolismo pulmonar multisegmentario, con signos de sobrecarga del ventricular derecha. Leve derrame pleural derecho, sugerente de hemotórax. Atelectasias subsegmentarias bibasales y en lóbulo medio. Adenopatías mediastínicas. Aerobilia.